Hallazgos: Examen con buena opacificación de la arteria pulmonar y sus ramas y artefacto de respiración de predominio de las bases. No se observan defectos de llene compatibles con trombos. Tronco de la arteria pulmonar mide 24 mm de diámetro. Aorta ascendente de diámetro normal alto, 40 mm Cardiomegalia , con relación vd/vi < 1. Grandes vasos mediastínicos sin alteraciones. Vasos carotídeos de trayecto tortuoso. No se observan adenopatías mediastínicas. Árbol traqueobronquial principal permeable. No se identifican focos de condensación ni nódulos mayores a 5 mm. Ascenso del hemidiafragma derecho, con atelectasias subsegmentarias de ambos lóbulos inferiores, Enfisema bilateral centrolobulillar y paraseptal. No se identifica derrame pleural ni pericárdico.
Impresión diagnóstica: Examen negativo para tromboembolismo pulmonar. . IMPRESION TOMOGRAFICA: Examen sin evidencias de tromboembolismo pulmonar.